Informe de TC de tórax

Descripción de hallazgos:
Tráquea y bronquios principales permeables. En segmento anterior del LSD se observa un nódulo calcificado de 4mm y otro cisural de 5 mm que probablemente corresponda a un linfonodo. No se observan otros nódulos ni focos de condensación. Tenue enfisema centrolobulillar y quiste enfisematoso de 10 mm en el LSI. Grandes vasos mediastínicos de trayecto y calibre normales. Calcificaciones parietales aórticas, coronarias, en la arteria subclavia izquierda e incidentalmente se visualiza en el origen de la arteria renal izquierda. No se observa derrame pleural ni neumotórax. No se observan adenopatías mediastínicas, hiliares ni parietales. Corazón de tamaño normal. No hay derrame pericárdico. Estructura ósea sin hallazgos relevantes que consignar.

Impresión:
Enfisema pulmonar. Ateromatosis aorto-coronaria.